Tomografía computada de tórax

Hallazgos:
Vía aérea principal permeable. No se observa focos de condensación ni nódulos pulmonares de morfología sospechosa. Superficie pleural lisa, sin derrame. Grandes vasos mediastínicos permeables y de calibre normal, con placas de ateroma parcialmente calcificadas parietales aórticas. Numerosas varices adyacentes al esófago distal y a la unión gastroesofágica. Corazón de tamaño normal. Calcificaciones en los velos de la válvula aórtica. No se observa derrame pericárdico. Calcificaciones en arterias coronarias. No se observa adenopatías. Imagen sacular bien delimitada con contenido líquido y gas de 18 mm en la región posterolateral cervical derecha, por detrás del lóbulo tiroideo derecho, sin alteraciones del tejido adiposo circundante,. No se observa lesiones óseas de carácter agresivo.

Impresión:
Varices esofágicas. Ateromatosis aortocoronaria. Lesión sacular cervical posterior derecha, que pudiera corresponder a un divertículo esofágico.